Descripción de hallazgos:
Árbol traqueo-bronquial principal permeable, de calibre normal, en particular no se identifica dilatación bronquial. Pulmones sin imágenes de condensación ni nódulos pulmonares sospechosos. Pequeña opacidad nodular de 3mm paracisural en lóbulo medio, con el aspecto de un linfonodo intrapulmonar. Grandes vasos mediastínicos de trayecto y calibre normales. Tronco de la arteria pulmonar mide 21 mm. Superficies pleurales y pericardio sin alteraciones. Corazón de tamaño normal. Tejido tímico bilobulado y de contornos definidos en mediastino anterior, con algunas áreas de densidad grasa. No se identifican linfonodos mediastínicos mayores de 10mm. Algunos linfonodos de 6 mm paraaórticos. Esqueleto torácico sin lesiones traumáticas ni destructivas evidentes.

Impresión:
Examen sin hallazgos patológicos significativos..